Tomografía computada de tórax
Descripción de hallazgos: Árbol traqueo-bronquial principal permeable. Bronquiectasias de aspecto arrosariado predominantemente en lóbulos superiores y medio. Engrosamiento intersticial con retículo intralobulillar, asociado a bronquiolectasias por tracción, principalmente en língula, lóbulo medio y lóbulo inferior derecho. Al comparar con estudio previo ha aumentado el vidrio esmerilado en forma significativa, destacando ademas la aparicion de opacidades nodulares centrolobulillares mal definidas, bilaterales de predominio en lóbulos inferiores. Enfisema paraseptal y centrolobulillar de predominio en lóbulos superiores, sin cambios. No se observan focos de condensación. Cambios postquirúrgicos del segmento anterior del lóbulo superior derecho, sin cambios. Pericardio sin alteraciones. Corazón de tamaño normal. Grandes vasos mediastínicos de trayecto y calibre normales. Adenopatías hiliares bilaterales, paratraqueales inferiores derechas, subcarinales y prevasculares, sin cambios significativos respecto a estudio previo. Pequeño nódulo tiroideo derecho sin cambios. Esqueleto torácico sin lesiones destructivas.
Impresión: Enfermedad pulmonar difusa fibrosante, con características de neumonitis por hipersensibilidad crónica asociado a signos de reagudización. Enfisema pulmonar. Adenopatías hiliares y mediastínicas, sin cambios respecto a estudio previo